Descripción de hallazgos:
Insuflación pulmonar adecuada. No se observa nódulos pulmonares. El árbol tráqueo bronquial principal se observa permeable. Las estructuras vasculares mediastínicas no presentan alteraciones. No se observa linfonodos mediastínicos aumentados de tamaño. Corazón de tamaño normal. No se observa derrame pleural. No se observa derrame pericárdico.

Impresión:
Control de Ca renal. No se observa signos de diseminación intratorácica de su enfermedad de base.